Tomografía computada de tórax
Hallazgos: Arbol traqueo-bronquial principal permeable. No se observan imágenes de condensación. Opacidad en vidrio esmerilado en segmento posterior del lóbulo inferior derecho, sin cambios respecto a examen previo. Nódulo pulmonar en lóbulo inferior izquierdo (imagen 81), sin cambios respecto a estudio previo. No se observan otras imágenes nodulares sospechosas. Superficies pleurales sin alteraciones. Corazón de tamaño normal. Persiste leve derrame pericárdico, de menor cuantía que en examen previo. Catéter con reservorio en pared torácica derecha, con extremo distal en vena cava superior. Grandes vasos mediastínicos son de calibre y trayecto conservado. No se observan linfonodos mediastínicos aumentados de tamaño. Cambios degenerativos multisegmentarios en columna dorsal.
Impresión: Nódulo pulmonar en lóbulo inferior izquierdo, sin cambios respecto a estudio previo.